Tomografía computada de tórax
Antecedentes clínicos: Sospecha de cáncer vesical. Tabaquismo.
Hallazgos: Vía aérea principal permeable. No se observa imágenes de condensación ni nódulos pulmonares mayores de 5 mm de diámetro. Atelectasias lineales en lóbulo medio y língula. Superficies pleurales y pericardio sin alteraciones. Corazón de tamaño normal. Grandes vasos mediastínicos de calibre y trayecto normal. Leve ateromatosis aórtica y coronaria. No se observa linfonodos mediastínicos aumentados de tamaño. Espondilosis dorsal, pequeño hemangioma en el cuerpo vertebral de T7. No se observa lesiones óseas traumáticas ni destructivas en el esqueleto torácico.
Impresión: Ateromatosis aórtica-coronaria.